TOMOGRAFÍA COMPUTADA DE TÓRAX

DESCRIPCIÓN DE HALLAZGOS:
Pulmones adecuadamente insuflados. Tráquea y bronquios principales permeables, de calibre y trayecto conservados. Grandes vasos mediastínicos de calibre y trayecto normales. Algunas calcificaciones ateromatosas en el cayado aórtico. La aorta ascendente mide 27 mm, la aorta descendente mide 24 mm. El tronco de la arteria pulmonar mide 22 mm. No se observan adenopatías mediastínicas. En el parénquima pulmonar persiste un tenue patrón en mosaico , sin cambios respecto a estudio previo disponible del 28 de septiembre de 2011. Fina banda atelectásica subsegmentaria en el segmento medial del lóbulo medio derecho. Corazón de tamaño normal. No se observa derrame pericárdico. No se observa derrame pleural ni neumotórax.

IMPRESIÓN:
Patrón de atenuación en mosaico, sin cambios respecto a exámenes previos.